Tomografía computada de tórax
Descripción de hallazgos: Vía aérea central permeable. Disminución de las opacidades en vidrio esmerilado y de la extensión de las condensaciones en língula y lóbulos inferiores, siendo reemplazadas actualmente por condensaciones periféricas de menor densidad y de distribución en banda con marcado respeto subpleural, que comprometen todos los lóbulos pulmonares, en mayor medida, los inferiores. Se asocia a algunas dilataciones bronquiolares. No se ha agregado derrame pleural ni pericárdico. Corazón de tamaño normal. Calcificaciones coronarias. Grandes vasos mediastínicos de trayecto y calibre normal. Tronco de la arteria pulmonar mide 28 mm. Placas de ateroma cálcicas en aorta y troncos supraaórticos. No han aparecido adenopatías mediastínicas. Disminución de la densidad hepática. Calcificación de aspecto secuelar suprarrenal derecha, sin cambios. No se observa lesiones óseas de aspecto agresivo.
Impresión: Progresión del compromiso pulmonar hacia focos de condensación con características imagenológicas similares a una neumonía en organización. Resto sin cambios.